Informe de TC de tórax

Hallazgos:
Comprometiendo la aurícula izquierda se observa una extensa lesión hipodensa que se extiende desde la orejuela hacia la válvula mitral, y prolapsa hacia el ventrículo izquierdo. Contacta ampliamente con la región más alta de la aurícula. Esta lesión presenta una densidad de 40 UH aproximadamente en los cortes precoces y 20-25 UH en los cortes tardíos. Las cámaras cardíacas muestran aumento del diámetro del ventrículo y aurícula derechas, con un índice VD-VI mayor de 1. El tronco de la arteria pulmonar está aumentado de calibre, mide 3.1 cm, mayor a la aorta ascendente adyacente. En el parénquima se aprecian extensas áreas de condensación y aumento de densidad en vidrio esmerilado de distribución preferentemente central asociado a septos engrosados y moderado derrame pleural bilateral simétrico. No se observan evidencias de tromboembolismo pulmonar. Tráquea y bronquios principales permeables. Tubo traqueal bien situado. Sonda enteral con un loop en el esófago distal. En el mediastino se observan algunos linfonodos aumentados de tamaño en situación prevascular y paratraqueal.

Impresión:
Hallazgos tomográficos compatibles con insuficiencia cardíaca. Extensa lesión intraauricular que se prolapsa hacia el ventrículo izquierdo. Como primera posibilidad esta lesión corresponde a un mixoma. Signos de hipertensión pulmonar.